TC DE TÓRAX

DESCRIPCIÓN DE HALLAZGOS:
Tráquea y bronquios permeables, de calibre conservado. Parénquima pulmonar sin focos de condensación ni nódulos mayores de 3 mm. Focos aislados de enfisema pulmonar para septal y leve fibrosis en las bases. Volumen enfisematoso de 2,9 cm en el lóbulo inferior derecho. No se observa derrame pleural. Grandes vasos de trayecto normal. La aorta ascendente mide 42 mm y la descendente 26 mm. El tronco de la arteria pulmonar principal mide 31 mm. Ateroesclerosis aórtica y de arterias coronarias. Corazón de tamaño normal. Pericardio sin alteraciones Linfonodos hiliares y mediastínicos normales. El lóbulo tiroideo derecho levemente aumentado de tamaño con una tenue opacidad nodular en su espesor.

IMPRESIÓN:
Leve enfisema y leves cambios fibrosos en las bases pulmonares. Ateroesclerosis aórtica y de arterias coronarias. Aumento de calibre de la aorta ascendente Leve aumento de calibre del tronco de la arteria pulmonar principal. Probable nódulo tiroideo derecho